TC de tórax

Hallazgos:
Árbol tráqueo-bronquial principal permeable. Grandes vasos mediastínicos de trayecto y calibre normal. Pulmones bien insuflados, sin imágenes de condensación ni nódulos. Opacidades en banda de aspecto atelectasico en ambos lóbulos inferiores. No se observa derrame pleural. No se observa linfonodos mediastínicos aumentados de tamaño. Corazón de tamaño normal. Extensas placas de ateroma calcificadas aorticas. Placas calcificadas de arterias coronarias. Bocio nodular izquierdo. Cambios degenerativos de columna dorsal.

Impresión:
Examen sin evidencia de diseminación intratoracica. Leve enfisema centrolobulillar de predominio en lóbulos superiores. Ateromatosis aortica y coronaria. Bocio nodular.